TOMOGRAFÍA COMPUTADA DE TÓRAX

DESCRIPCIÓN DE HALLAZGOS:
Árbol traqueo-bronquial principal permeable. Engrosamiento bronquial difuso. Pulmones adecuadamente insuflados, sin imágenes de condensación. Estabilidad de las tenues y numerosas opacidades centrolobulillares en vidrio esmerilado de predominio en lóbulos superiores. Persiste sin cambios significativos nódulo de 5 mm en el segmento superior del lóbulo inferior izquierdo (imagen 181). No han aparecido otros nódulos. Superficies pleurales y pericardio sin alteraciones. Corazón de tamaño normal. Grandes vasos mediastínicos de trayecto y calibre normales. Placas de ateroma parcialmente calcificadas aórticas. Aumento de tamaño de la mayoría de las adenopatías mediastínicas e hiliares, a modo de ejemplo una paratraqueal derecha, actualmente mide 15 mm (antes 12 mm), una subaórtica de 13 mm (antes 11 mm), una subcarinal mide 10 mm (antes 8 mm) y una hiliar derecha de 20 mm (previo 11 mm). También han aumentado de tamaño algunas adenopatías cervicales inferiores derechas de 10 a 20 mm, determinando compresión de la vena yugular interna ipsilateral, la que se encuentra permeable. Esqueleto torácico visible sin lesiones destructivas.

IMPRESIÓN:
Aumento de tamaño de adenopatías mediastínicas e hiliares bilaterales y cervicales inferiores derechas. Nódulo pulmonar izquierdo sin cambios. Signos de bronquiolitis respiratoria, posiblemente en relación con hábito tabáquico. Ateromatosis aórtica.